INFORME DE TC DE TÓRAX

HALLAZGOS:
Tráquea con leve deformidad y engrosamiento focal parietal anterolateral derecho que no ha variado, probablemente cicatricial secundario a traqueostomía previa. Atelectasia en banda crónica al lingular y pequeña banda atelectásica en el segmento basal anterior del lóbulo inferior derecho. No se han agregado áreas de condensación ni lesiones nodulares pulmonares. Quistes aéreos subpleurales en língula de hasta 18 mm, sin cambios. No hay evidencias de derrame pleural. Corazón de tamaño conservado. Arteria pulmonar de calibre normal. Aorta de calibre normal. No se han agregado adenopatías mediastínicas. No se han agregado lesiones óseas.

IMPRESIÓN:
Examen sin evidencias de diseminación secundaria y sin cambios significativos.